TC de tórax
Descripción de hallazgos: Tronco de la arteria pulmonar adecuadamente contrastado y permeable, mide aprox. 21 mm de diámetro. No se observan defectos de llene sugerentes de trombos en sus ramas principales ni segmentarias. Corazón de tamaño normal. No se observan trombos intracavitarios. Árbol tráqueo-bronquial principal permeable. Grandes vasos mediastínicos de trayecto y calibre normal. Pulmones bien insuflados, sin sombras de condensación. Nódulo de 4 mm en el segmento anterior del lóbulo superior izquierdo. No se observa derrame pleural. No se observa linfonodos mediastínicos aumentados de tamaño.
Impresión: Examen negativo para TEP. Nódulo pulmonar izquierdo de naturaleza indeterminada.